INFORME DE TC DE TÓRAX

DESCRIPCIÓN DE HALLAZGOS:
Traquea y bronquios principales permeables. Imágenes densas en bronquio fuente derecho que persisten post tos, y que pueden representar invasión. Extenso enfisema paraseptal bilateral de predominio apical con presencia de bulas, las mayores ubicadas en ápice pulmonar derecho de hasta 60 mm, sin cambios. Neumatocele en língula descrito en examen previo, sin cambios. Han aumentado de tamaño casi todos los nódulos pulmonares respecto a examen previo, los que se mantienen estables son el nódulo cavitado de 8.5 mm en el segmento anterior del LSI (IM 48), el nódulo de 3.0 mm en el segmento lateral del LII que impresiona de similar tamaño que en examen previo. (IM 96) y el nódulo sólido de 9 mm en el segmento medial del LM (IM 121) Gran masa mediastínica derecha de hasta 70 mm, sin cambios morfológicos evidentes respecto a examen previo. Imágenes de condensación y vidrio esmerilado apicales derechas, sin cambios. Corazón y pericardio sin alteraciones. Grandes vasos mediastínicos de trayecto y calibre normales. El tronco de la arteria pulmonar mide 27 mm, no se observa infiltración tumoral en sus paredes. Significativa estenosis por compresión extrinseca del trionco venoso derecho, VCS permeable. Adenopatías sin cambios significativos respecto a examen previo. Esqueleto torácico sin lesiones destructivas, acuñamiento con aspecto de fractura flexocompresiva de T10. Quistes simples renales izquierdos, el mayor en tercio superior de 36 mm. Reservorio quimioterapia en zona pectoral izquierda con su extremo distal en tronco venoso braquiocefálico izquierdo.

IMPRESIÓN:
Masa mediastínica tumoral conocida sin cambios respecto a examen previo. Lesión tumoral apical derecha que no presenta modificaciones respecto a examen anterior. Múltiples nódulos pulmonares, la mayoría de mayor tamaño respecto a examen previo. Enfisema buloso apical Quistes renales izquierdos. Fractura flexocompresiva dorsal baja. Estenosis por compresion del tronco venoso derecho.